Tomografía computada de tórax

Hallazgos:
Árbol traqueo bronquial principal permeable. No se observan imágenes de condensación. Los nódulos calcificados ubicados en el pulmón derecho se mantiene sin cambios respecto al examen previo (imágenes 47 y 67). No se observa aparición de nuevos nódulos. Persisten las atelectasias subsegmentarias en lóbulo medio y língula. El engrosamiento pleural liso bibasal con imágenes hiperdensas en su espesor, secundarios a pleurodesis, persiste sin cambios. Pericardio sin alteraciones. Corazón de tamaño normal. Ateromatosis cálcica aórtica y arterias coronarias. Placas de ateroma parcialmente calcificadas en el origen de la arteria subclavia derecha, con disminución significativa de calibre de su lumen. Restantes vasos mediastínicos de trayecto y calibre normales. No se observa linfonodos mediastínicos aumentado de tamaño. Adenopatia de 6 mm yuxtafrénica derecha. Esqueleto torácico sin lesiones traumáticas ni infiltrativas evidentes. Ancla en el húmero derecho. Reservorio de quimioterapia en región pectoral izquierda con catéter con su extremo distal en vena braquiocefálica izquierda.

Impresión:
Sin cambios significativos respecto a tomografía previa.